Hallazgos:
Tráquea y bronquios principales permeables. Pulmones marcadamente hipo insuflados, presentando focos de relleno alveolar mal delimitados en segmentos basales de ambos lóbulos inferiores. No se reconoce focos cavitados. No hay derrame pleural ni pericárdico significativos. Corazón aumentado de tamaño, calcificación severa e imagenes de stent en arterias coronarias. Calcificación leve del arco aórtico. Arteria pulmonar de calibre normal. Sonda enteral por esófago torácico con extremo distal dirigido hacia abdomen. Varices adyacentes al tercio distal del esófago. Vía venosa derecha con extremo distal en vena cava superior.

Impresión:
Focos de consolidación bibasales, compatible con focos neumónicos, por su distribución plantean aspiración. Cardiopatía coronaria.